DESCRIPCIÓN DE HALLAZGOS: Tráquea y bronquios fuente se encuentran permeables. Masa de aspecto neoplásico parcialmente definida en la región central del lóbulo superior izquierdo, con compromiso del hilio ipsilateral, que se extiende al mediastino izquierdo contactando el pericardio. Esta lesión determina atelectasia completa del lóbulo superior izquierdo, amputa el bronquio del lóbulo superior, la vena pulmonar superior y la arteria pulmonar izquierda, con presencia de flujo filiforme hacia la arteria interlobar ipsilateral. Presencia de circulación colateral a través de arterias bronquiales hacia el pulmón izquierdo. Aumento de calibre de la aorta ascendente hasta 40 mm. Ateromatosis aórtica calcificada Pulmón derecho sin focos de condensación o nódulos pulmonares. Enfisema pulmonar centrilobulillar bilateral. Pequeño derrame pleural izquierdo. Moderado derrame pericárdico Numerosas adenopatías cervicales bilaterales, mediastínicas prevasculares, paratraqueales inferiores bilaterales y superiores derechas, subcarinales, paraesofágicas, hiliares bilaterales y paraórticas de hasta 46 mm. Las adenopatías cervicales inferiores determinan compresión de la vena yugular interna izquierda y de la vena braquiocefálica derecha, las que se encuentran permeables. Corazón de tamaño normal. No se observa lesiones óseas torácicas destructivas. Nódulo tiroideo derecho, parcialmente calcificado en su periferia. Lesión focal en el segmento V-VI del lóbulo hepático derecho, con realce periférico nodular y centro hipodenso, que mide hasta 45 mm, sugerente de un hemangioma. Lesión quística de aspecto simple en polo superior del riñón derecho.
IMPRESIÓN: Masa pulmonar central izquierda de aspecto neoplásico, según lo descrito, que se extiende al mediastino asociada a numerosas adenopatías hiliares, mediastínicas y cervicales bilaterales. Moderado derrame pericárdico. Leve derrame pleural izquierdo Enfisema pulmonar bilateral Ateromatosis aórtica calcificada. Leve dilatación de aorta ascendente.